Descripción de hallazgos:
Persiste un pequeño foco de condensación periférico residual en el segmento basal lateral del lóbulo inferior izquierdo asociado a pequeña colección líquida y engrosamiento del espacio subpleural. No se observa otro foco de condensación pulmonar. El árbol tráqueo bronquial principal se observa permeable. Vena cava izquierda persistente desembocando en el seno coronario. Corazón discretamente desplazado hacia la derecha. No se observa derrame pericárdico.